Informe de TC de tórax
Hallazgos: Artefacto por movimiento respiratorio, que degrada la calidad del estudio. Examen con buena opacificación de la arteria pulmonar y sus ramas. No se observa defectos de llene compatibles con trombos. Tronco de la arteria pulmonar aumentado de calibre, mide 32 mm de diámetro. Cámaras cardiacas de tamaño conservado, con relación VD/VI menor 1. Aorta y vasos supraaórticos de calibre de trayecto y calibres, conservados. Adenopatías paratraqueales inferiores derechas de hasta 25 mm, paratraqueales inferiores izquierdas de hasta 12 mm, prevasculares de hasta 31 mm, cervicales inferiores de hasta 27 mm, paraesofágicas de hasta 21 mm, hiliares bilaterales de hasta 21 mm. Superficies pleurales y pericardio sin alteraciones. Árbol traqueo-bronquial principal permeable. Incontables nódulos pulmonares bilaterales en todos los segmentos pulmonares, de diferentes tamaños, de distribución al azar, de hasta 15 mm. Enfisema pulmonar paraseptal y centrolobulillar bilateral. Engrosamiento septal bilateral. Lesiones óseas mixtas en cuerpos vertebrales de la columna dorsal y en arcos costales. Lesiones focales hepáticas de hasta 20 mm. Riñón izquierdo aumentado de tamaño, con aumento de la densidad del tejido adiposo adyacente y leve engrosamiento de la fascia perirrenal. Lesión focal renal izquierda parcialmente calcificada de hasta 46 mm. Conglomerado de adenopatías retroperitoneales izquierdas de 68 x 50 mm. Nódulos subcutáneos y en la fascia muscular escapular a derecha de hasta 18 mm. Nódulo sólido en el recto abdominal izquierdo de 33 mm.
Impresión: Sin evidencias de tromboembolismo pulmonar. Adenopatías hiliares, cervicales bajas, mediastínicas y retroperitoneales, nódulos pulmonares bilaterales, lesiones óseas torácicas y nódulos de partes blandas compatibles con compromiso secundario. Leve aumento de calibre de la arteria pulmonar.